TC DE TÓRAX
DESCRIPCIÓN DE HALLAZGOS: Árbol tráqueo-bronquial principal permeable. Grandes vasos mediastínicos de trayecto y calibre normal. Pulmones bien insuflados, sin imágenes de condensación. Persiste nódulo de 3 mm, ubicado en el segmento anterior del LSI. No se observa derrame pleural. No se observa linfonodos mediastínicos aumentados de tamaño. Corazón de tamaño normal. Catéter de quimioterapia central que ingresa por vía subclavia izquierda y llega hasta la vena cava superior.
IMPRESIÓN DIAGNÓSTICA: Control de nódulo pulmonar izquierdo, estable.